TC de tórax
Descripción de hallazgos: Masa pulmonar del lóbulo superior derecho conocida, heterogénea, con invasión mediastínica, que en este control se observa de mayor tamaño (mide 70 x 56 x 103mm). El pulmón derecho se ha atelectasiado completamente, excepto el segmento más apical. Engrosamiento difuso de la pleura derecha, de aspecto neoplásico secundario, de hasta 14mm de espesor y de similar apariencia al examen previo. Persiste un derrame loculado derecho, sin cambios significativos respecto a examen anterior. Estenosis de la vena cava superior secundaria a compresión extrínseca y muy probablemente infiltración tumoral por la masa pulmonar conocida. En este control ha aumentado la estenosis, observándose paso filiforme del contraste y extensa circulación venosa colateral, que explica el diagnóstico de referencia. Arteria pulmonar de calibre normal, permeable. Las ramas arteriales pulmonares no presentan defectos de llene que sugieran trombos, sin embargo las ramas del lóbulo medio se encuentran parcialmente estenosadas por la masa. Persisten varios nódulos pulmonares izquierdos, algunos han aumentado de tamaño y ha disminuido el patrón en árbol en brote. Resto del estudio sin cambios relevantes.
Impresión: Masa pulmonar de aspecto neoplásico, que infiltra del lóbulo superior derecho y la pleura ipsilateral con extensión al mediastino, de mayor tamaño que en estudio previo. Estenosis secundaria de la vena cava superior, de mayor cuantía que en estudio anterior y con circulación venosa colateral extensa lo que explica el diagnóstico de referencia. Sin evidencia de tromboembolismo pulmonar.